Hallazgos: Se compara con TAC previo del 28 de Marzo. El foco de condensación del lóbulo inferior derecho ha disminuido persistiendo una banda atelectásica en el segmento basal anterior y lateral. El foco de condensación que compromete el segmento posterior del lóbulo superior derecho también ha disminuido, persistiendo actualmente un patrón de tipo reticular y algunas áreas en vidrio esmerilado. No han aparecido nuevos focos de condensación. En el lóbulo inferior izquierdo y en la língula se observa algunas finas bandas atelectásicas. No se observa derrame pleural. El árbol tráqueo bronquial principal se observa permeable. Sonda transesofágica avanzada hasta el nivel del cardias.